TC DE TÓRAX

HALLAZGOS:
Adecuado contraste de la arteria pulmonar y sus ramas principales. No se observa defectos de llene en el árbol arterial pulmonar compatibles con trombos. Tronco de la arteria pulmonar de calibre normal, mide 23 mm de diámetro. Cámaras cardiacas de tamaño conservado, con relación VD/VI < 1. Restantes vasos mediastínicos sin alteraciones. Ateromatosis aórtica. No se observan linfonodos mediastínicos aumentados de tamaño. Superficies pleurales y pericardio sin alteraciones. Árbol traqueo-bronquial principal permeable. Bronquiectasias aisladas en el segmento anterior del lóbulo superior derecho. Pulmones sin imágenes de condensación. Dos pequeños nódulos de 2 mm en los segmentos anterior y apical del lóbulo superior derecho. No se observa nódulos sospechosos. Esqueleto torácico sin lesiones traumáticas ni infiltrativas evidentes. Nódulo tiroideo izquierdo de 7 mm.

IMPRESIÓN:
Examen sin evidencias de tromboembolismo pulmonar. Ateromatosis aórtica. Bronquiectasias en lóbulo superior derecho. Pequeño nódulo tiroideo izquierdo.